Descripción de hallazgos: Árbol traqueo-bronquial principal permeable. Mínimo enfisema pulmonar sin cambios. No se observan imágenes de condensación. Ha aparecido un nódulo sólido de 5 mm en el segmento superior del LID (imagen 79). Superficies pleurales y pericardio sin alteraciones. Corazón de tamaño normal. Grandes vasos mediastínicos de trayecto y calibre normales. Ateromatosis cálcica de la aorta. No se observan linfonodos mediastínicos aumentados de tamaño. Catéter con reservorio en región supraclavicular izquierda, sin cambios. Resto sin variaciones.
Impresión diagnóstica: Nódulo sólido pulmonar en LID, de reciente aparición. Resto sin cambios significativos.